TOMOGRAFÍA COMPUTADA DE TÓRAX
DESCRIPCIÓN DE HALLAZGOS: Árbol traqueo-bronquial principal permeable. Bronquiectasias y bronquiolectasias por tracción bilaterales. Extensa panalización de predominio subpleural y basal, sin variación significativa. Han aparecido opacidades difusas en vidrio esmerilado asociados a engrosamiento septal con aspecto en empedrado y áreas de consolidación subpleurales de predominio en lóbulos superiores y medio. No se observa derrame pleural ni neumotórax. Corazón de tamaño aumentado, con derrame pericárdico de leve cuantía. Calcificaciones del plano valvular aórtico Grandes vasos mediastínicos de trayecto y calibre normales. Ateromatosis cálcica del arco aórtico y vasos supraaórticos. Adenopatías mediastínicas e hiliares bilaterales de 18 mm. Cambios degenerativos del esqueleto torácico. Ascitis.
IMPRESIÓN: Presencia de vidrio esmerilado difuso bilateral. Hallazgos imagenológicos inespecíficos para neumonía COVID 19, por lo que se debe incluir este y otros diagnósticos diferenciales. Enfermedad pulmonar intersticial difusa con elementos de fibrosis conocida, sin cambios. Leve derrame pericárdico. Adenopatías mediastínicas e hiliares. Ateromatosis aórtica. Ascitis.